TOMOGRAFÍA COMPUTADA DE TÓRAX

DESCRIPCIÓN DE HALLAZGOS:
Vía aérea central permeable. Algunas secreciones en tráquea y bronquio fuente derecho. No se observa focos de condensación. Pequeños focos en vidrio esmerilado, parcheados, bilaterales, peribroncovasculares en los lóbulos superiores. Engrosamiento septal liso leve, también en lóbulos superiores. Mosaico de perfusión pulmonar bilateral. Superficies pleurales y pericardio sin alteraciones. Corazón de tamaño muy aumentado, a expensas de crecimiento de cavidades derechas, con una relación VD/VI mayor a 1. Calcificaciones coronarias. Acentuada dilatación de la arteria pulmonar, mide 36 mm, también están dilatadas las ramas de la arteria pulmonar periféricas, especialmente en los lóbulos inferiores. Placas ateromatosas parietales calcificadas en el arco y en la aorta descendente. No se observa linfonodos mediastínicos aumentados de tamaño. Esqueleto torácico sin lesiones destructivas evidentes. Vía venosa central ingresando por la extremidad superior izquierda, con extremo distal en la aurícula derecha. Signos de daño hepático crónico asociado a hipertensión portal, descritos en exámenes previos.

IMPRESIÓN:
Signos tomográficos de hipertensión pulmonar, con elementos de síndrome hepatopulmonar. Focos parcheados en vidrio esmerilado en lóbulos superiores, inespecíficos, pueden ser de origen inflamatorio o hemorrágico. Ateromatosis aórtica y coronaria.